TC de tórax
Hallazgos: Árbol traqueo-bronquial principal permeable. Pulmones adecuadamente insuflados, sin imágenes de condensación ni nódulos. Superficies pleurales y pericardio sin alteraciones. Corazón de tamaño normal. Grandes vasos mediastínicos de trayecto y calibre normales. Pequeñas calcificaciones adyacentes al tronco de la vena ácigos. No se observan linfonodos mediastínicos aumentados de tamaño. Esqueleto torácico sin lesiones traumáticas ni destructivas evidentes. En cortes abdominales superiores se observa un engrosamiento parietal de aspecto inflamatorios de colon transverso hacia el ángulo esplénico y colon descendente.
Impresión: Signos de colitis de transverso y descendente. Resto del examen sin hallazgos de significado patológico.